INFORME DE TC DE TÓRAX
HALLAZGOS: Aorta permeable, no se observa flap de disección ni hematoma intramural, presenta extensa enfermedad ateromatosa calcificada y no calcificada, destacando una placa ulcerada no calcificada en el arco y otra similar en la aorta descendente infrarrenal. Las medidas de la aorta son las siguientes (en mm): Plano valvular 26 x 21, región sinusal 34 x 35 x 30, unión sinotubular 31 x 35, aorta ascendente proximal 42 x 45, aorta ascendente distal 34 x 35, arco transverso 30 x 31, istmo 34 x 35, descendente proximal 27 x 28, supradiafragmática 26 x 26. Troncos supraaórticos permeables, con algunas placas ateromatosas, especialmente el origen de la arteria subclavia izquierda, no obstructivas. Arterias coronarias permeables, con ateromatosis difusa. El origen de la arteria CD es filiforme, angulado, los restantes segmentos presentan escaso desarrollo. El tronco izquierdo es un vaso largo, de 20 mm, ramas DA y circunfleja permeables. No se observa signos de by-pass aortocoronario o desde arterias mamarias. Score de calcio coronario de 92 UA-. Las arterias mamarias miden, 2.2 mm, permeables. Corazón de tamaño normal, con aumento de grosor de las paredes del ventrículo izquierdo, la pared septal mide 14 mm y la pared lateral del VI 10 mm. No se observa derrame pericárdico. Fracción de eyección del VI estimada en 80%. Válvula aórtica tricúspide, con calcificaciones en los velos, que dan un score de calcio de 1901 UA. Tronco pulmonar permeable, mide 29 mm. No se observa derrame pleural. Adenopatía subaórtica de 11 mm. Vía aérea principal permeable. Secreciones en tráquea distal y bronquios principales. Leve enfisema pulmonar paraseptal y centrolobulillar. No se observa focos de condensación ni nódulos pulmonares de aspecto sospechoso. Opacidades en vidrio esmerilado y leve engrosamiento septal periférico en los lóbulos inferiores, con algunas imágenes reticulares, sin panal ni bronquiectasias por tracción. Sin lesiones óseas de carácter agresivo. Estrecho contacto entre el pericardio y la tabla interna del esternón, distancia mínima en el cuerpo distal de 4 mm. No hay signos de esternotomía previa.
IMPRESIÓN: Signos de valvulopatía aórtica. Dilatación de aorta ascendente. Hipertrofia ventricular izquierda. Enfermedad ateromatosa difusa aortocoronaria y de troncos supraaórticos, con placas ulceradas en arco y aorta infrarrenal. Enfisema pulmonar. Enfermedad pulmonar intersticial con patrón indeterminado para neumonía intersticial usual. Adenopatía subaórtica, inespecífica.